HALLAZGOS:
Arbol traqueobronquial principal permeable. Nódulo pulmonar de forma alargada, en el segmento anterior del lóbulo superior derecho, de 4 mm. No observo masas pulmonares. No hay signos de enfermedad pulmonar intersticial. Pequeño foco periférico de condensación en el segmento basal posterior del lóbulo inferior derecho. En el mediastino no se observa adenopatías. Aorta torácica dilatada hasta 4,5 cm en la porción ascendente, presenta ateromatosis mixta difusa y una placa ulcerada a nivel del tercio distal. Placa ateromatosa coronaria. Corazón aumentado de tamaño. No hay derrame pleural ni pericárdico.

IMPRESIÓN:
Pequeño nódulo pulmonar de lóbulo superior derecho, de aspecto tomográfico indeterminado. Ectasia de la aorta ascendente. Cardiomegalia. Placa ulcerada de la aorta descendente.